Informe de TC de tórax
Descripción de hallazgos: Tráquea y bronquios principales permeables. Masa pulmonar sólida, de densidad heterogénea, con áreas hipodensas de aspecto necrótico y cavitaciones, de aproximadamente 60 x 46 x 64 mm, ubicada predominantemente en el segmento medial del lóbulo medio, que contacta el borde cardiaco derecho y la superficie pleural y se extiende al tejido adiposo epicárdico adyacente. Enfisema paraseptal y centrolobulillar bilateral de predominio en lóbulos superiores. Algunas bronquiectasias en el segmento superior del lóbulo inferior derecho. No se observa derrame pleural ni neumotórax. Grandes vasos mediastínicos de calibre y trayecto conservados. El tronco de la arteria pulmonar mide 28 mm, la aorta ascendente mide 35 mm y la aorta descendente mide 27 mm, de diámetro mayor respectivamente. Ateromatosis mixta en la aorta y troncos supraaórticos. Corazón de tamaño normal. No se observa derrame pericárdico. Linfonodos paratraqueales superiores e inferiores bilaterales, prevasculares, subaórticos, subcarinales, paraaórticos bilaterales, supraclaviculares e hiliares a derecha de hasta 10 mm en la región paratraqueal derecha. Lesiones quísticas reanles y hepáticas, de hasta 15 mm en el riñón derecho. Esqueleto torácico sin lesiones óseas traumáticas o destructivas evidentes. Pequeña hernias hiatal por deslizamiento y diafragmática posterior derecha con contenido adiposo.
Impresión: Masa pulmonar de aspecto neoplásico en el lóbulo medio, según lo descrito. Linfonodos mediastínicos bilaterales, supraclaviculares e hiliares derechos aumentados de tamaño. Enfisema pulmonar. Pequeñas bronquiectasias en lóbulo inferior derecho. Ateromatosis mixta aórtica y de troncos supraaórticos.